TOMOGRAFÍA COMPUTADA DE TÓRAX

HALLAZGOS:
Tráquea y bronquios principales permeables y de calibre normal. En el parénquima pulmonar no se observan nódulos ni focos de condensación. Superficies pleurales normales, sin derrame. Grandes vasos de configuración y calibre normal. Corazón de tamaño normal. No se observa linfonodos hiliares o mediastínicos aumentados de tamaño. Glándulas suprarrenales sin alteración. Catéter de quimioterapia con extremo en vena cava superior.

IMPRESIÓN:
Examen sin hallazgos sugerentes de diseminación secundaria intratorácica.